Descripción de hallazgos: Artefacto de movimiento respiratorio, lo que degrada la calidad de imagen. Árbol traqueo-bronquial principal permeable. No se observan imágenes de condensación. Atelectasia pasiva de los segmentos basales de ambos lóbulos inferiores. Enfisema centrolobulillar aislado. Leve derrame pleural bilateral, sin realce de las hojas pleurales. Pericardio sin alteraciones. Corazón de tamaño aumentado. calcificación severa de arterias coronarias. Grandes vasos mediastínicos de trayecto y calibre normales. Ateromatosis calcificada de aorta torácica. Adenopatías mediastínicas paratraqueales inferiores izquierdas y subcarinales de hasta 12 mm. Esqueleto torácico sin lesiones traumáticas ni infiltrativas evidentes.
Impresión diagnóstica: Leve derrame pleural bilateral. Atelectasias bibasales. Adenopatías mediastínicas. Cardiomegalia. Ateromatosis aortocoronaria.